INFORME DE TC DE TÓRAX

HALLAZGOS:
Árbol traqueo-bronquial principal permeable. Sin imágenes de condensación ni nódulos mayores de 5 mm. Tenues opacidades en vidrio esmerilado confluentes peribroncovasculares en el lóbulo medio. Corazón de tamaño normal. Calcificación coronaria izquierda. Aorta elongada, de calibre normal. No hay representación de la vena yugular interna izquierda y la vena braquiocefálica izquierda es pequeña, esto se asocia a numerosas pequeñas colaterales venosas lumbares, en pared torácica y mediastino superior. No se observa linfonodos mediastínicos aumentados de tamaño. Esqueleto torácico sin lesiones infiltrativas. Espondilosis dorso-lumbar.

IMPRESIÓN:
No se observa imágenes de diseminación secundaria. Opacidades en vidrio esmerilado en el lóbulo medio, posiblemente de origen inflamatorio. Signos de trombosis venosa crónica yugular y braquiocefálica izquierda. Ateromatosis coronaria.